TOMOGRAFÍA COMPUTADA DE TÓRAX
HALLAZGOS: No hay signos de neumotórax, ni neumomediastino. Árbol traqueo-bronquial principal permeable. Pulmones adecuadamente insuflados, sin imágenes de condensación ni nódulos. Superficies pleurales y pericardio sin alteraciones. Corazón de tamaño normal. Grandes vasos mediastínicos de trayecto y calibre normales. No se observan linfonodos mediastínicos aumentados de tamaño. Múltiples fracturas con signos de consolidación en evolución en arcos laterales de la 4°,5° y 6° y arcos posteriores de las 8°, 9°, 10° y 11° costillas izquierdas. Implantes mamarios bilaterales sin alteraciones.
IMPRESIÓN: Saludan atenta